TOMOGRAFÍA COMPUTADA DE TÓRAX

ANTECEDENTES:
Enfermedad pulmonar intersticial. Obs es exacerbación versus infección. Tumor pulmonar. Se dispone de tomografía de diciembre de 2016 y Angiotac de junio de 2017

HALLAZGOS:
Tráquea y bronquios permeables. Se han acentuado los signos de fibrosis pulmonar al comparar con estudio previo, con mayor reticulado y bronquiectasias por tracción en todos los lóbulos. En algunas zonas los quistes periféricos se confunden con panal. Área de aumento atenuación en vidrio esmerilado en la mismas zonas de retículo. No se observan focos de condensación ni signos de infección. Opacidad nodular en el lóbulo superior izquierda, sin cambios de tamaño. Aorta torácica de calibre aumentado, mide 42 mm en la región ascendente. El cayado mide 32 mm en la aorta descendente 32 mm. Placas de calcio la pared aórtica y arterias coronarias. Arteria pulmonar aumentada de calibre, mide 32 mm. Corazón de tamaño normal. Catéter venoso de quimioterapia con extremo en VD. En el mediastino contactando la pared del cayado aórtico se observa una masa de 5,1 x 4,4 cm de contorno bien delimitado y homogénea sin uso de contraste, que se relaciona con la presencia adenopatías en un estudio anterior. No se observan adenopatías hiliares. Linfonodos cervicales inferiores y axilares normales. Esófago distendido con gas en el tercio inferior. Estructura ósea destaca una lesión esclerótica del cuerpo vertebral de T11, inespecífica.

IMPRESIÓN DIAGNÓSTICA:
Enfermedad pulmonar intersticial con signos de progresión de la fibrosis al comparar con estudio previo. No se observan signos sugerentes de exacerbación o infección. Masa del mediastino de aspecto neoplásico. Catéter de quimioterapia en el VD.